TOMOGRAFÍA COMPUTADA DE TÓRAX
HALLAZGOS: Árbol traqueo-bronquial principal permeable. Persiste la formación quística de 13 mm en el lóbulo inferior derecho, en relación al trayecto de un bronquio segmentario, que impresiona una bronquiectasia periférica aislada, sin cambios. Además existen algunas bronquiectasias periféricas en el segmento superior del lóbulo inferior derecho, que impresiona sin cambios significativos en los controles. Los estudios anteriores son parcialmente comparable dada la diferencia de grosor de corte. No se han agregado otras alteraciones en el parénquima pulmonar. No se observa focos de condensación ni nódulos sospechosos. Atelectasias subsegmentarias en lóbulo superior izquierdo y en ambas bases pulmonares. No se observa engrosamiento ni derrame pleural. Tampoco hay signos de neumotórax. Corazón con prominencia del VI. Prótesis valvular aórtica. No se observa engrosamiento ni derrame pericárdico. Grandes vasos mediastínicos de trayecto y calibre conservados. Ateromatosis calcificada aortocoronaria. No se identifican adenopatías hiliares ni mediastínicas. Cambios degenerativos en la columna dorsolumbar. No se observa lesión ósea traumática ni destructiva. Suturas de esternotomía indemnes.
IMPRESIÓN: Bronquiectasias periféricas en el segmento superior del lóbulo inferior derecho. Imagen quística relacionada que posiblemente también corresponde a una bronquiectasia. Impresionan sin cambios al comparar con estudios previos. Prótesis valvular aórtica. Ateromatosis calcificada aortocoronaria.